TC de tórax
Hallazgos: Vía aérea principal permeable. Engrosamiento bilateral de las paredes bronquiales, especialmente en lóbulos superiores. No se observa focos de condensación ni derrame pleural. Persiste pequeño nódulo de 3 mm en el segmento medial del lóbulo medio, sin variaciones. No han aparecido nuevos nódulos. Ya no son evidentes las opacidades en vidrio esmerilado descritas previamente en los lóbulos superiores. Grandes vasos mediastínicos de trayecto y calibre conservados. Corazón de tamaño normal. Reservorio subcutáneo torácico anterior izquierdo, con catéter con extremo en aurícula derecha. Linfonodos mediastínicos de tamaño normal. Esqueleto torácico sin lesiones destructivas.
Impresión diagnóstica: Pequeño nódulo del lóbulo medio, estable en tamaño.